TC DE TÓRAX

HALLAZGOS:
Ascenso del hemidiafragma derecho. Árbol traqueo-bronquial principal permeable. No se observa focos de condensación. Nódulo sólido bien definido en segmento basal posterior del lóbulo inferior izquierdo de 9 mm (Imagen 278), sin variaciones. No han aparecido nódulos de aspecto sospechoso. Moderado enfisema centrolobulillar y paraseptal, principalmente en segmentos basales de lóbulo inferior izquierdo, sin cambios significativos. Superficies pleurales y pericardio sin alteraciones. Corazón de tamaño normal. Grandes vasos mediastínicos de trayecto y calibre normales. Ateromatosis cálcica de arterias subclavias, coronarias y aórtica. No se observa linfonodos mediastínicos aumentados de tamaño. Pequeña hernia hiatal por deslizamiento. Esqueleto torácico sin lesiones traumáticas ni infiltrativas evidentes. Espondilosis dorsal. Fusión de cuerpos vertebrales T11 y T12.

IMPRESIÓN DIAGNÓSTICA:
Enfisema pulmonar. Nódulo pulmonar de lóbulo inferior izquierdo, de naturaleza indeterminada, estable. Ateromatosis cálcica aortocoronaria. Hernia hiatal.